HALLAZGOS: Árbol tráqueo-bronquial principal permeable. Grandes vasos mediastínicos de trayecto y calibre normal. Tronco arteria pulmonar mide 28. Pulmones bien insuflados, sin imágenes de condensación ni nódulos. No se observa derrame pleural. No se observa linfonodos mediastínicos aumentados de tamaño. Corazón de tamaño normal. Pericardio sin derrame. Calcificaciones parietales del arco aortico y aorta descendente.
IMPRESIÓN: Examen sin signos de diseminación intratoracica. Ateromatosis calcica aortica.